DESCRIPCIÓN DE HALLAZGOS:
Válvula aórtica de morfología tricúspide. Dilatación aneurismática de la aorta ascendente proximal, de morfología fusiforme, que alcanza los 50 mm de calibre máximo y se extiende desde la unión sino-tubular hasta el cayado aórtico proximal, sin cambios significativos de su calibre. El resto de la aorta torácica es de calibre y trayecto conservado en todos sus segmentos. Leve ateromatosis aórtica parcialmente calcificada, sin placas vulnerable. Medidas de la aorta: Segmento Medida (mm) Anillo valvular aórtico 30 x 23 Porción sinusal 33 x 33 x 35 Unión sino-tubular 32 x 31 Aorta ascendente proximal 51 x 48 Aorta ascendente distal 30 x 29 Arco aórtico transverso 26 x 26 Arco aórtico distal 24 x 24 Istmo 25 x 24 Aorta descendente 23 x 23 Aorta infradiafragmática 21 x 20 Aorta a la altura del tronco celíaco 22 x 21 Aorta a la altura de la arteria mesentérica superior 20 x 22 Aorta a la altura de las arterias renales 18 x 19 Aorta infrarrenal 17 x 17 Tronco de la arteria pulmonar de calibre normal, mide 21 mm. Dilatación leve de arterias bronquiales provenientes desde arco aórtico y aorta descendente, sin cambios. Corazón de tamaño normal. No se observa derrame pericárdico. No se identifica linfonodos mediastínicos mayores de 10 mm. Tráquea y bronquios principales permeables, de calibre normal. Bandas parenquimatosas con algunas calcificaciones, asociadas a bronquiectasias por tracción en los segmentos apicales, LM y segmento basal posterior y lateral del LII, de aspecto cicatricial, asociado a patrón de atenuación en mosaico. Bandas atelectásicas en lóbulo medio y lóbulos inferiores. No se identifican imágenes de condensación. Esqueleto torácico sin lesiones destructivas. Espondilosis de columna dorsal. Lesión de estirpe lipomatosa en el espesor del músculo dorsal ancho izquierdo, de similares características.

IMPRESIÓN:
Aneurisma fusiforme de la aorta ascendente que compromete la región tubular, sin signos de complicación actual ni cambios significativos respecto a estudio previo. Dilatación de arterias bronquiales. Cambios de aspecto secuelar pleuropulmonares bilaterales y signos sugerentes de bronquiolitis constrictiva.